DESCRIPCIÓN DE HALLAZGOS: Árbol traqueo-bronquial principal permeable. No se observa focos de condensación. Los múltiples nódulos pulmonares que se controla han aumentado significativamente de tamaño y algo menos en número.. A modo representativo, los de mayor tamaño ubicados en el LSD miden hasta 22 mm (previamente 11 mm, imagen 90), en lóbulo superior izquierdo de 20 mm (previamente de 9 mm, imagen 122), en lóbulo inferior izquierdo de hasta 23 mm (antes de 9 mm, imagen 187 e imagen 165). y los del LII de hasta 20 mm (previamente 9 mm, imagen 209). Enfisema paraseptal apical leve, sin cambios. Suturas quirúrgicas y bandas de retracción bilaterales sin cambios. Engrosamiento pleural posterior en el segmento superior del LID sin cambios. Superficie pericárdica con un nódulo que la contacta a izquierda. Corazón de tamaño normal. Grandes vasos mediastínicos de calibre y trayecto normales. Menor calibre de la vena yugular derecha, que puede estar en contexto de trombosis parcial crónica. No se observa linfonodos mediastínicos aumentados de tamaño. Esqueleto torácico sin lesiones infiltrativas evidentes. Hernia hiatal.
IMPRESIÓN: Aumento de tamaño y número de los nódulos pulmonares bilaterales compatibles con metástasis. Engrosamiento pleural posterior en el LID sin cambios. Resto del examen sin nuevos hallazgos.